INFORME DE TC DE TÓRAX
DESCRIPCIÓN DE HALLAZGOS: Examen limitado por artefactos de movimiento lo que impide una adecuada visualización de ramas subsegmentarias. Se obtiene una adecuada opacificación de la arteria pulmonar y sus ramas, no se observan imágenes endoluminales sugerentes de trombosis. Árbol tráqueo-bronquial principal permeable. Grandes vasos mediastínicos de trayecto y calibre normal. Pulmones bien insuflados, sin imágenes de condensación con pequeño nodulo de 5 mm inespecifico en segmento superior del inferior derecho Finas bandas atelectásica de base pulmonar izquierda. No se observa derrame pleural. No se observa linfonodos mediastínicos aumentados de tamaño. Corazón de tamaño normal. No se observa derrame pericárdico.
IMPRESIÓN: Examen negativo para TEP. Pequeño nodulo inespecifico en segmento superior del inferior derecho